Hallazgos:
Se logra adecuado contraste a nivel de arteria pulmonar y ramas segmentarias. No se observa defectos de llene sugerentes de trombos. Arteria pulmonar a nivel de la bifurcación de calibre normal, mide 27 mm. Cámaras cardiacas de tamaño normal, sin desviación de septo y con relación VD/VI menor a 1. Pericardio sin alteraciones. Aorta de calibre normal, con mínimas calcificaciones parietales. Árbol tráqueo-bronquial principal permeable, con engrosamiento bronquial e impactaciones mucosas en segmentos basales. Severo enfisema centrolobulillar y paraseptal difuso. No se observa imágenes de condensación ni nódulos sospechosos. Atelectasia en banda en el lóbulo inferior izquierdo. Moderado derrame pleural derecho, sin signos de tabicación y laminar a izquierda. No se observa linfonodos mediastínicos aumentados de tamaño. Sonda enteral avanzada hasta estómago. Catéter venoso subclavio izquierdo con extremo en vena innominada. No se observa lesiones óseas infiltrativas

Impresión diagnóstica:
Examen sin evidencias de tromboembolismo pulmonar. Enfisema pulmonar severo. Derrame pleural derecho moderado y laminar izquierdo.